Tomografía computada de tórax

Hallazgos:
Cambios postquirúrgicos de cirugía de reemplazo valvular mitral, con prótesis mecánica. Válvula aórtica tricúspide, con calcificaciones. Leve dilatación de la aorta ascendente distal. Restantes segmentos de la aorta torácica de calibre normal. No se identifican flap de disección, hematomas intramurales ni estenosis significativas. Remanente del sitio de canulación en arco aórtico. Las medidas aproximadas de la raíz y aorta torácica son: Anillo: 32 x 20 mm, región sinusal 36 x 35 x 34 mm, unión seno tubular 28 mm, aorta ascendente proximal 38 mm, ascendente distal 43 mm, arco proximal 34 mm, arco distal 30 mm, istmo aórtico 25 mm, aorta torácica descendente máximo 28 mm y a nivel del diafragma 27 mm. Troncos vasculares supraaórticos de configuración habitual, permeables, con algunas placas ateromatosas calcificadas, sin estenosis significativas. Origen habitual de los vasos coronarios, con algunas calcificaciones. No se identifican arterias bronquiales dilatadas mayores de 2 mm en el segmento torácico. Tráquea y bronquios principales permeables. Persisten algunas imágenes de impactación mucosa de la vía aérea distal. Engrosamiento bronquial difuso bilateral. Bronquiectasias cilíndricas y bronquiolectasias por tracción en lóbulo superior izquierdo y segmento superior del lóbulo inferior ipsilateral. No se han agregado focos de condensación. Persiste la disminución de volumen y atelectasia parcial del lóbulo inferior izquierdo, particularmente el segmento superior, con leve realce pleural, sin identificar engrosamientos nodulares. No se observa derrame pleural. Pericardio fino, sin derrame. Enfisema centroacinar con distorsión de la arquitectura pulmonar y algunas áreas con menor representación vascular, mayor hacia las regiones apicales. Leve enfisema paraseptal. Pequeños nódulos pulmonares bilaterales de hasta 5mm y opacidad nodular en vidrio esmerilado del segmento basal lateral del lóbulo inferior izquierdo sin cambios. Quiste aéreo del lóbulo inferior derecho, sin cambios. Crecimiento de cavidades cardíacas izquierdas. Calcificaciones en vasos coronarios. Tronco de la arteria pulmonar de 31 mm. No identifico linfonodos mediastínicos mayores 10 mm. Esqueleto torácico sin lesiones agresivas. Imagen esclerótica inespecífica en el arco costal posterior de la décima costilla derecha sin cambios. Suturas de esternotomía en línea media, continuas. Pequeño nódulo tiroideo derecho de 4 mm. Dispositivo de marcapaso en región pectoral izquierda, con electrodo en pared de la región apical ventricular derecha. Colelitiasis e imagen quística renal derecho.

Impresión diagnóstica:
Estudio torácico sin evidencia de sangrado activo. Algunos signos inflamatorios de la vía aérea. Bronquiectasias en lóbulo superior e inferior izquierdos. Enfisema pulmonar destructivo y signos de bronquiolitis constrictiva. Pequeños nódulos pulmonares sólidos y uno subsólido, de naturaleza indeterminada, sin cambios. Crecimiento de cavidades cardíacas izquierdas con severa dilatación AI. Leve dilatación de la aorta ascendente, ateromatosis aortocoronaria y de vasos supraaórticos. Resto del estudio sin cambios.